Descripción de hallazgos: Tráquea y bronquios principales permeables. Se ha instalado un tubo pleural derecho, que cursa por el quinto espacio intercostal hacia posterior, con su extremo distal en cavidad pleural a nivel del segmento superior del lóbulo inferior derecho. Resolución prácticamente completa del derrame pleural derecho, siendo actualmente laminar. No se aprecian lóculos. Mínimo neumotórax apical derecho y moderado enfisema de las partes blandas de la pared torácica en relación a la inserción del tubo. Atelectasia parcial del lóbulo superior e inferior derecho y bandas atelectásicas en lóbulo medio. Calcificaciones en el espesor del las atelectasias del lóbulo inferior derecho.También en pulmón izquierdo se observan algunas bandas atelectásicas en la base. Tenues y escasas opacidades en vidrio esmerilado peribroncovasculares y periféricas en áreas insufladas de los lóbulos superior derecho y medio. No se observan nódulos de aspecto sospechoso. Mediastino en línea media. Corazón de tamaño normal, sin derrame pericárdico. Grandes vasos mediastínicos de trayecto y calibre normales. Mínima calcificación en aorta ascendente. No se observan adenopatías mediastínicas. Resto sin nuevos hallazgos.
Impresión: Opacidades en vidrio esmerilado del pulmón derecho posiblemente determinado por fenómenos de colapso y reexpansión pulmonar. Parece poco probable un origen inflamatorio infeccioso. Atelectasias parcial del LSD y LID. Prácticamente se ha resuelto el derrame pleural derecho, siendo actualmente laminar. Enfisema de la pared toracoabdominal y mínimo neumotórax apical derechos, como hallazgos esperables en contexto de drenaje pleural.